Tomografía computada de tórax
Descripción de hallazgos: Arbol traqueobronquial principal permeable, con discreta desviación de la tráquea hacia derecha. Disminución de volumen del lóbulo superior derecho, con bronquiectasias por tracción y ocupación del espacio alveolar del parénquima que rodea estas estructuras bronquiales. Escasas imágenes de enfisema paraseptal en ambos lobulos superiores. Vasos mediastínicos de calibre y trayecto conservado. No se observa neumotórax, ni zonas de vidrio esmerilado ni panalización. No se observa derrame pleural. No se observan linfonodos mediastínicos aumentados de tamaño. Corazón de tamaño normal.
Impresión: Atelectasia del lobulo superior derecho, de aspecto cicatricial. Las imágenes de ocupación del espacio alveolar pueden indicar un cuadro infeccioso o de otra naturaleza asociado.